Tomografía computada de tórax
Hallazgos: Vía aérea principal permeable. No se observa focos de condensación. Pequeños nódulos pulmonares bilaterales menores de 5 mm sin cambios. La opacidad pulmonar focal subpleural del segmento basal lateral del lóbulo inferior derecho no presenta cambios significativos de tamaño, la porción nodular sólida delimitable mide 10 mm, está rodeada de vidrio esmerilado y produce leve retracción del parénquima adyacente. Lesión quística en el segmento superior del lóbulo inferior derecho de 5 mm, también sin cambios (imagen 162). No se observa derrame pleural. Grandes vasos mediastínicos permeables y de calibre conservado. Algunas calcificaciones parietales aórticas. Corazón de tamaño conservado. No se observa derrame pericárdico ni adenopatías. Nódulos tiroideos derechos, el mayor heterogéneo en el lóbulo derecho de 20 mm. Reservorio de quimioterapia subcutáneo pectoral derecho, con extremo de catéter en vena cava superior. Pectus excavatum. No se observa lesiones óseas de carácter destructivo. Persiste sin cambios de esclerosis del cuerpo vertebral T4.
Impresión: Estabilidad de los nódulos pulmonares bilaterales. Resto sin cambios.